INFORME DE TC DE TÓRAX

HALLAZGOS:
Árbol traqueo bronquial principal permeable. Fino retículo periférico asociado a tenue vidrio esmerilado bilateral, levemente mayor hacia la lingula y bases pulmonares. No se observa panal. No se observan imágenes de condensación ni nódulos sospechosos. No se observa derrame pleural. Corazón de tamaño normal. Leve derrame pericárdico. Grandes vasos mediastínicos de trayecto y calibre normales. Calcificación de arterias coronarias. No se observa linfonodos mediastínicos mayores de 10 mm. Esqueleto torácico sin lesiones traumáticas ni infiltrativas evidentes.

IMPRESIÓN:
Examen sin signos de diseminación intratorácica de primario conocido. Signos incipientes de enfermedad pulmonar intersticial, con elementos de fibrosis. Leve derrame pericárdico. Ateromatosis cálcica de arterias coronarias.